INFORME DE TC DE TÓRAX

HALLAZGOS:
Tráquea y bronquios principales. Pulmones sin condensaciones ni nódulos sospechosos. Nódulo calcificado en el lóbulo inferior derecho, benigno. Superficies pleurales conservadas, sin derrame. No se observa linfonodos mediastínicos aumentados de tamaño. Linfonodos calcificados subcarinales. Grandes vasos mediastínicos de calibre y trayecto conservado. Corazón de tamaño normal. Ateromatosis coronaria izquierda. Esofágo dilatado con contenido líquido. Hernia hiatal por deslizamiento con ascenso del fondo gástrico al tórax. Pequeñas hernias diafragmáticas posteriores, con contenido adiposo.

IMPRESIÓN DIAGNÓSTICA:
Hernia hiatal por deslizamiento. Ateromatosis coronaria.